TOMOGRAFÍA COMPUTADA DE TÓRAX
DESCRIPCIÓN DE HALLAZGOS: Árbol traqueo-bronquial principal permeable. Escasas secreciones en bronquio fuente derecho. No se observa focos de condensación ni nódulos sospechosos mayores de 3 mm. Opacidades atelectásicas basales izquierdas y subsegmentarias del segmento lingular inferior. Trazas de enfisema centrolobulillar. Superficies pleurales y pericardio sin alteraciones. Corazón de tamaño normal. Grandes vasos mediastínicos de trayecto y calibre conservado. Aorta abdominal en sus segmentos visibles con escasas placas ateromatosas calcificadas. No se observan linfonodos mediastínicos mayores de 10 mm. Imagen esclerótica parcialmente visible en la cabeza humeral izquierda, con densidad mayor a 1000 UH. Cambios degenerativo dorsolumbares.
IMPRESIÓN DIAGNÓSTICA: Trazas de enfisema pulmonar. Ateromatosis aórtica. Imagen esclerótica humeral izquierda, que se sugiere evaluar en forma dirigida, considerar radiografía de hombro como estudio inicial.